Informe de TC de tórax

Descripción de hallazgos:
El tronco de la arteria pulmonar y sus ramas se opacifican adecuadamente tras la administración de medio de contraste. El trombo de arteria interlobar izquierda a desaparecido, persistiendo una fina membrana residual. El trombo a nivel de la bifurcación de lar arteria segmentarias basales anterior y lateral ha disminuido de tamaño. No se observan nuevos trombos. La relación ventrículo derecho - izquierdo es cercana a 1. El tronco de la arteria pulmonar mide 23 mm de diámetro. Aorta y grandes vasos permeables. No se identifica linfonodos mediastínicos mayores de 10 mm de diámetro. Corazón de tamaño conservado. No se identifica derrame pericárdico. Las condensaciones de ambas bases pulmonares y segmento inferior de la língula se observan de menor tamaño que en examen previo. No se observa derrame pleural.

Impresión:
Examen sin evidencia de tromboembolismo pulmonar actual.